Tomografía computada de tórax

Hallazgos:
Tráquea y bronquios fuentes permeables. Grandes vasos mediastínicos de calibre y trayecto conservado. Calcificaciones parietales a nivel del arco aórtico y aorta descendente. Derrame pleural derecho de moderada cuantía, posiblemente loculado. En el tercio superior se observa imágenes sugerentes de engrosamiento pleural nodular ¿metástasis? Condensación comprometiendo globalmente los segmentos basales del lóbulo inferior derecho y parcialmente el segmento superior de este lóbulo. Esta condensación presenta componente atelectásico importante, posiblemente pasivo por el derrame pleural. Derrame pleural izquierdo leve. Aumento de grosor del intersticio axial y periferico en ambos lóbulos superiores ¿edema cardiogénico? ¿linfangitis carcinomatosa? Adenopatías paratraqueales bilaterales y subcarinal, esta última mide 1,9 cm. Dilatación del esófago y dudoso engrosamiento focal a nivel del esófago medio. No se puede caracterizar mejor por la falta de contraste. Calcificaciones de las arterias coronarias.